Tomografía computada de tórax
Hallazgos: Árbol tráqueo-bronquial principal permeable. Grandes vasos mediastínicos de trayecto y calibre normal. Se observan defectos de llene en arterias para el segmento basal lateral del LID y segmento posterior del LSD. Derrame pleural bilateral, con atelectasias pasiva de segmentos posteriores. Tubo de drenaje pleural izquierdo in situ. A izquierda se observa un engrosamiento pleural significativo, que en porciones superiores comprime el parénquima pulmonar con atelectasia del LSI, y adquiere la configuración de una masa de 8 cm con captación de contraste. Condensación del segmento lingular superior No se observa linfonodos mediastínicos aumentados de tamaño. Corazón aumentado de tamaño. Se observa n gran trombos auricular izquierdo de 31 mm.
Impresión: Signos tomográficos de tromboembolismo pulmonar. Trombo intracavitario auricular izquierdo. Engrosamiento pleural izquierdo de aspecto neoplásico. Derrama pleural bilateral, mayor a derecha.